Hallazgos: Aorta torácica de calibre conservado en todos sus segmentos, tortuosa con extensas placas ateromatosas parcialmente calcificadas que no determinan estenosis significativa. No se identifican imágenes de disección, ni formaciones aneurismáticas. Vasos supraaórticos permeables, con algunas placas ateromatosas parcialmente calcificadas que no determina estenosis significativas. Arteria pulmonar de calibre normal, mide 25 mm de diámetro. Cardiomegalia global. Ateromatosis cálcica coronaria. Stents de revascularización miocárdica. No se observa derrame pericárdico. Linfonodos mediastínicos de tamaño normal. Vía aérea permeable. Atelectasias subsegmentarias bibasales. No se observan imágenes de condensación ni nódulos sospechosos. No se observa derrame pleural. Esqueleto torácico sin lesiones óseas traumáticas ni destructivas.
Impresión diagnóstica: No se observan signos de disección aortica. Extensa ateromatosis aórtica y de vasos supraaórticos. Ateromatosis coronaria. Cardiomegalia. Atelectasias subsegmentarias bibasales.